TC DE TÓRAX
HALLAZGOS: Vía aérea principal permeable. No se observa focos de condensación. Derrame pleural bilateral moderado, de mayor cuantía a derecha, asociado a atelectasias pasivas. De significativa mayor cuantía que en estudio previo. Opacidad nodular de 11 mm en el segmento superior del lóbulo inferior izquierdo (imagen 130) y pequeños nódulos pulmonares bilaterales de hasta 4 mm, sin cambios. Enfisema paraseptal y centrolobulillar leve. Grandes vasos del mediastino permeables y de calibre conservado. Catéteres yugulares derecho, con extremo distal en vena cava superior. Catéter subclavio izquierdo con extremo distal insinuado en aurícula derecha. Ateromatosis aórto-coronaria y en troncos supraaórticos. Corazón de tamaño normal. Adenopatía supra aórtica adyacente a la arteria subclavia izquierda, de 15 mm (imagen 51). Esqueleto torácico sin lesiones infiltrativas. Sonda enteral con extremo distal infradiafragmatico.
IMPRESIÓN: Derrame pleural bilateral moderado, asociado a atelectasias pasivas, de significativa mayor cuantía respecto a estudio previo . Adenopatía supra aórtica.